Tomografía computada de tórax
Hallazgos: Árbol tráqueo-bronquial principal permeable. Grandes vasos mediastínicos de trayecto y calibre normal. Pulmones bien insuflados, sin imágenes de condensación ni nódulos sospechosos. Pequeño quiste pulmonar de 7mm en segmento anterior del LSD, inespecífico. No se observa derrame pleural. No se observa linfonodos mediastínicos aumentados de tamaño. No se observan lesiones traumáticas o destructivas en el esqueleto torácico. Corazón de tamaño normal. Pequeños nódulos hipodensos tiroideos derechos, de hasta 4mm.
Impresión: Pequeños nódulos tiroideos derechos. Resto del examen sin hallazgos patológicos.